TC DE TÓRAX

DESCRIPCIÓN DE HALLAZGOS:
Arteria pulmonar adecuadamente contrastada (400 UH) de calibre normal, mide 22 mm a nivel del tronco. No se observan defectos de llene sugerentes de tromboembolismo pulmonar. Aorta de calibre y trayecto normal. Corazón de tamaño normal. Relación VD/VI menor de uno. No se observan adenopatías mediastínicas. Edema del tejido mediastínico y celular subcutáneo. Moderado derrame pleural bilateral asociado a atelectasias segmentarias de ambos lóbulos inferiores. Limitación en la evaluación del parénquima pulmonar por presencia de atelectasias pasivas. Engrosamiento de septos interlobulillares. Lesiones líticas de aspecto agresivo en esternón, costillas, cuerpos vertebrales y escapulas. En relación a los elementos posteriores izquierdos de D4 se observa una lesión lítica con masa de partes blandas asociada, que se insinua hacia el canal medular en su aspecto posterolateral izquierdo.

IMPRESIÓN:
Examen negativo para TEP. Moderado derrame pleural bilateral asociado a atelectasias bibasales. Signos de edema intersticial pulmonar, mediastínico y del tejido celular subcutáneo. Lesiones osteolíticas múltiples de aspecto agresivo, considerar mieloma múltiple. Lesion litica en elementos posteriores de D4 con masa de partes blandas que se insinua en el canal medular. Se sugiere caracterizar con RM.